Tomografía computada de tórax
Hallazgos: Se obtuvo adecuada representación del tronco y las ramas de la arteria pulmonar. El tronco de la arteria pulmonar de calibre normal. Adecuada permeabilidad hasta nivel segmentario . La relación de diámetro entre ventrículo derecho y ventrículo izquierdo es menor a 1. Corazón de tamaño normal. Aorta torácica de calibre conservado y sin alteraciones parietales no hay derrame pericárdico. Campos pulmonares bien expandidos y sin opacidades ni signos de compromiso intersticial. Árbol traqueo bronquial permeable. No observo derrame pleural, ni pericárdico.
Impresión: Examen sin evidencias de tromboembolismo pulmonar.